Tomografía computada de tórax

Hallazgos:
Árbol traqueo bronquial principal permeable. Las estructuras vasculares mediastínicas no presentan alteraciones. Cámaras cardíacas de tamaño normal. No se observa linfonodos mediastínicos aumentados de tamaño. Persiste el nódulo de 4,5 mm de diámetro, en el segmento medial de lóbulo medio. No presenta variaciones respecto a examen del 3 de Febrero del 2011. Adyacente a el se observa dos pequeños nódulos calcificados, tambien sin variaciones.

Impresión:
Pequeño nódulo pulmonar de naturaleza indeterminada, estable en tamaño.